Hallazgos: Árbol traqueo-bronquial principal permeable. Pulmones adecuadamente insuflados, no se observan focos de condensación ni nódulos sospechosos. Material de sutura en la periferia de los segmentos superiores de los lóbulos inferiores, asociado a algunas opacidades de aspecto residual. Superficies pleurales y pericardio sin alteraciones. Grandes vasos mediastínicos de trayecto y calibre conservado. Ateromatosis-cálcica en aorta, arterias coronarias y vasos supra aórticos. Corazón de tamaño conservado. Linfonodos mediastínicos menores de 10 mm, algunos parcialmente calcificados. Espondilosis dorsal. Acuñamiento leve anterior de T12.
Impresión diagnóstica: Control de cáncer de recto sin signos actuales de diseminación intratorácica de su patología de base. Ateromatosis cálcica-aorto coronaria y vasos supra aórticos.